INFORME DE TC DE TÓRAX
HALLAZGOS: Prótesis de aorta ascendente sin signos de complicación. Prótesis endovascular situada en lumen verdadero de la aorta descendente, cuyo extremo distal se ubica a nivel de T9 (hiato aórtico). En la región proximal se observa trombosis del lúmen falso y en la región distal de la endoprótesis se observa un flujo hacia lateral y posterior en el lúmen falso que se comunica con la disección clásica de la aorta abdominal. El lumen verdadero se extiende hasta la bifurcación ilíaca, continuándose con la arteria ilíaca derecha. No se identifican cambios inflamatorios ni signos de rotura inminente Ateromatosis aortica. Medidas de la aorta: Segmento Medida (mm) Anillo valvular aórtico 21 Porción sinusal 36 Aorta ascendente (protesis) 31 Arco aórtico transverso 33 Arco aórtico distal 35 Istmo 31 Aorta descendente (diámetro máximo) 62 Aorta infradiafragmática 59 Aorta a la altura del tronco celíaco 45 Aorta a la altura de la arteria mesentérica superior 43 Aorta a la altura de las arterias renales 39 Aorta infrarrenal 39 Prótesis de la arteria iliaca común y externa izquierda, sin cambios. Persiste aneurisma de la arteria iliaca interna izquierda parcialmente trombosado, mide hasta 35 mm. La arteria mesentérica superior, tronco celíaco y arteria renal derecha emergen desde el lumen verdadero, son de calibre y trayecto normal. La arteria renal Izquierda también se encuentra permeable y emerge desde le lumen falso a nivel de punto de reentrada mencionado anteriormente. Tronco de la arteria pulmonar de 28 mm de diámetro. Corazón aumentado de tamaño, con relación VD/VI < 1. Placas de ateroma calcificadas en arterias coronarias. Linfonodos mediastínicos de tamaño normal. Superficies pleurales y pericardio sin alteraciones. Árbol traqueo-bronquial principal permeable. Pulmones adecuadamente insuflados, sin focos de condensación. Nódulo pulmonar calcificado en LID de 2.5 mm ( imagen 101) y nódulo pulmonar solido en LII de 3 mm( imagen 99). Suturas metálicas de estereotomía , bien situadas , sin fracturas
IMPRESIÓN: Protesis de aorta ascendente sin signos de complicación Endoprótesis de aorta descendente, amplia y permeable, situada en el lumen verdadero de una disección aortica antigua, sin cambios.